TOMOGRAFÍA COMPUTADA DE TÓRAX

DESCRIPCIÓN DE HALLAZGOS:
Imagen de seudoaneurisma de 30 por 11 mm dorsal a la prótesis de aorta ascendente, originada en un fino trayecto desde el techo de la aurícula izquierda, presenta significativa disminución de tamaño con respecto a estudio previo. No observo otras imágenes de seudoaneurisma. Liquido laminar mediastínico en torno a puentes aortocoronarios, aorta ascendente y derrame pericárdico de leve cuantía, que han disminuido con respecto a estudio previo, no hay colecciones mediastínicas delimitadas. Marcapasos con caja en pared torácica superior izquierda , electrodos en aurícula y ventrículo derechos. Puentes aortocoronarios para la DA y circunfleja permeables. Derrame pleural izquierdo laminar de menor cuantía que en estudio previo. Tráquea y grandes bronquios permeables, parénquima pulmonar parcialmente insuflado con atelectasia pasiva compresiva parcial del lóbulo izquierdo. Sutura de alambre del esternón con elementos continuos, no observo osteólisis evidente. En la imagen de abdomen superior se observan múltiples infartos esplénicos antiguos, retractiles.

IMPRESIÓN:
Control postquirúrgico, demuestra disminución de tamaño de seudoaneurisma retroaórtico originado en el techo de la aurícula izquierda. Han disminuido la cantidad de líquido en mediastino, el derrame pleural izquierdo y el derrame pericárdico.